Informe de TC de tórax

Hallazgos:
Árbol traqueo-bronquial principal permeable. Pulmones adecuadamente insuflados. Se observan múltiples nódulos bilaterales, los mayores en ambos ápices de hasta 24 mm. Se observa condensación de los segmentos basales posterior y lateral izquierdo. Leve derrame pleural izquierdo. Corazón de tamaño normal, sin derrame pleural. Grandes vasos mediastínicos de trayecto y calibre normales. En esófago distal se observa endoprotesis bien posicionada, con engrosamiento parietal excéntrico, heterogéneo, de aspecto neoplásico, que alcanza un diámetro de hasta 23 mm de grosor hacia su pared lateral izquierda. Adyacente a este, se observa una colección hidroaérea de 36 x 43 x 67 de diámetros transverso, antero-posterior y longitudinal respectivamente, que impresiona depender de la masa esofágica. Se observa una adenopatía paraesofágica izquierda de hasta 11 mm y en el ligamento gastro-esofágico de hasta 16 mm. Tiroides aumentada de tamaño, con al menos dos nódulos heterogéneos el mayor de 23 mm en lóbulo tiroideo izquierdo. Esqueleto torácico sin lesiones traumáticas ni infiltrativas evidentes.

Impresión:
Colección hidroaérea en mediastino posterior izquierdo, secundario probablemente a perforación esofágica. Tumor esofágico, con endoprotesis. Nódulos pulmonares de aspecto secundario. Condensación basal izquierda. Nódulos tiroideos bilaterales.